Informe de TC de tórax
Hallazgos: Examen técnicamente adecuado, con buena opacificación de la arteria pulmonar y sus ramas. No se observan defectos de llene en el árbol arterial pulmonar compatibles con trombos. Tronco de la arteria pulmonar de 24 mm de diámetro. Cámaras cardiacas de tamaño conservado, con relación VD/VI menor a 1. No se observa derrame pericárdico. Grandes vasos mediastínicos de calibre conservado. No se observan linfonodos mediastínicos ni axilares aumentados de tamaño. No se observa derrame pleural. Árbol traqueo-bronquial principal permeable. No se observa foco de condensación ni nódulos sospechosos. Pequeñas bandas atelectásicas subsegmentarias basales izquierdas y lingular. En el esqueleto torácico no se observan lesiones óseas destructivas.
Impresión: Examen sin evidencia de tromboembolismo pulmonar.